INFORME DE TC DE TÓRAX
DESCRIPCIÓN DE HALLAZGOS: Árbol tráqueo-bronquial principal permeable. Bronquiestasias cilíndricas en los segmentos basal lateral y basal posterior derechos con aumento de grosor de las paredes y tapones mucosos en bronquios segmentarios y subsegmentarios.y banda atelectasica subsegmentaria. No se observa enfisema pulmonar Grandes vasos mediastínicos de trayecto y calibre normal. Ateromatosis cálcica aortica y de arterias coronarias. No se observa derrame pleural. No se observa linfonodos mediastínicos aumentados de tamaño. Corazón de tamaño normal. Cambios degenerativos de la columna torácica
IMPRESIÓN: Bronquiectasias cilíndricas en los segmentos mencionados Ateromatosis aortica y de arterias coronaria.